Informe de TC de tórax

Hallazgos:
Arbol traqueobronquial principal permeable. No hay imágenes de condensación ni nódulos sospechosos. Superficies pleurales y pericardio sin alteraciones. No hay derrame pleural ni pericárdico. Corazón de tamaño normal. Grandes vasos mediastínicos de trayecto y calibre normal. Presenta algunas placas ateromatosas calcificadas en cayado de la aorta. No se observan linfonodos mediastínicos aumentados de tamaño. Esqueleto torácico sin lesiones destructivas.

Impresión:
Examen sin hallazgos sugerentes de diseminación secundaria en el tórax. Ateromatosis aórtica.